Tomografía computada de tórax

Hallazgos:
Vía aérea principal permeable. No se observa focos de condensación. Banda atelectásica medial en el lóbulo medio. Tenues densidades micronodulares centrolobulillares bilaterales, de predominio en los lóbulos superiores. No se observa derrame pleural. Grandes vasos mediastínicos de calibre normal. Corazón de tamaño normal. Linfonodos mediastínicos de tamaño normal. Disminución difusa de la densidad hepática, compatible con infiltración grasa.

Impresión diagnóstica:
Leves cambios inflamatorios de la vía aérea distal.